Hallazgos: Pulmones adecuadamente insuflados. Tráquea y bronquios principales permeables, de calibre normal. No se observan focos de condensación. En la periferia del segmento lateral del lóbulo inferior izquierdo se observa nódulos sólidos de 3 y 4 mm. Nódulo de 2 mm en segmento lateral del LID. No se observa derrame pleural. Grandes vasos de trayecto normal. Subclavia derecha aberrante retroesofagica. La aorta ascendente presenta un diámetro de 30 mm, la descendente de 22 mm y el tronco de la arteria pulmonar de 28 mm. Corazón de tamaño normal. No se observan linfonodos aumentados de tamaño.
Impresión: Nódulos pulmonares de naturaleza indeterminada, podrían corresponder a linfonodos.